Tomografía computada de tórax
Hallazgos: Tráquea y bronquios principales permeables. Pulmones poco insuflados, atelectasias subsegmentarias en ambos lóbulos inferiores. Superficies pleurales, pericardio sin alteraciones. Corazón y grandes vasos mediastino de calibre y trayecto normal. Calcificación coronaria severa. Tiroides aumentada de tamaño, de densidad heterogénea. Vía venosa yugular izquierda con extremo distal en tronco venoso izquierdo. No observo neumotórax. No se demostró lesiones óseas destructivas.
Impresión: Atelectasias subsegmentarias basales. Bocio, hallazgos sugerentes de tiroiditis. Ateromatosis coronaria.